Descripción de hallazgos:
Árbol traqueo-bronquial principal permeable. Mínimo enfisema peraseptal focal en LSD. No se observa imágenes de condensación. No se observa nódulos sospechosos. Superficies pleurales y pericardio sin alteraciones. Corazón de tamaño normal. Grandes vasos mediastínicos de trayecto y calibre normales. Aorta ascendente mide 42 mm de diámetro. Ateromatosis calcificada de arco aórtico. Extensas calcificaciones en arterias coronarias. Linfonodo paratraqueal derecho levemente aumentada tamaño, mide 10 mm. Nódulo tiroideo derecho de 13 mm. Esqueleto torácico sin lesiones infiltrativas o destructivas evidentes. Espondilosis dorsal.

Impresión diagnóstica:
Leve enfisema pulmonar. Dilatación de aorta ascendente. Ateromatosis aórtica y coronaria.